Hallazgos: Árbol traqueo-bronquial principal permeable. No observo imágenes de condensación. Persisten sin variaciones los nódulos descritos en examen previo. No han aparecido nuevos nódulos. Mínimo enfisema paraseptal. Superficies pleurales y pericardio sin alteraciones. Corazón de tamaño normal. Grandes vasos mediastínicos de trayecto y calibre normal. Ateromatosis aórtica. El tronco de la arteria pulmonar mide 24 mm. No observo linfonodos mediastínicos aumentados de tamaño. Esqueleto torácico sin lesiones de aspecto infiltrativo.
Impresión diagnóstica: Pequeños nódulos pulmonares bilaterales, sin cambios. Ateromatosis aórtica. Mínimo enfisema pulmonar.